INFORME DE TC DE TÓRAX
HALLAZGOS: Árbol traqueo bronquial principal permeable. Nódulo sólido de 6 mm en el segmento basal lateral del lóbulo inferior derecho (imagen 168), de 2 mm en el segmento anterior del lóbulo superior izquierdo (imagen 82) y en segmento anterior de lóbulo superior derecho (imagen 105), de 3 mm en el segmento basal lateral del lóbulo inferior izquierdo (imagen 188) y de 6 mm en el segmento basal posterior del lóbulo inferior izquierdo (imagen 205). Nódulo alargado de 9 mm en la cisura mayor derecha, con aspecto de linfonodo intrapulmonar, estable. Leve enfisema pulmonar de predominio paraseptal y hacia los ápices. Atelectasia subsegmentaria en lóbulo medio, lóbulo inferior derecho y língula. Superficies pleurales y pericardio sin alteraciones. Corazón de tamaño normal. Grandes vasos mediastínicos de calibre y trayecto normales, permeables. Ateromatosis cálcica aórtica, con placas ulceradas en aorta descendente. Linfonodos mediastínicos de tamaño normal. Pequeño linfonodos hiliares. Focos escleróticos en arcos costales bilaterales y en cuerpos vertebrales, sin cambios.
IMPRESIÓN DIAGNÓSTICA: Nódulos pulmonares bilaterales de naturaleza indeterminada, sin cambios. Focos escleróticos óseos de aspecto secundario, estables. Leve enfisema pulmonar. Ateromatosis cálcica aórtica.